TC de tórax
Hallazgos: Árbol tráqueo bronquial principal permeable. Pulmones sin focos de condensación. Nódulo sólido - lobulado y con algunas espículas de 19 mm en el segmento lateral del lóbulo medio (Imagen 246, serie 1), que retrae la cisura mayor y menor, presenta broncograma aéreo y se encuentra en estrecha relación con el bronquio segmentario en su región distal. Además se observan varios nódulos de hasta 9 mm subpleurales en relación a las cisuras, el lóbulo inferior derecho y la superficie diafragmática. Nódulo sólido pulmonar de 6 mm en el segmento anterior del lóbulo superior izquierdo (Imagen 218). Superficies pleurales y pericardio sin alteraciones. Grandes vasos mediastínicos de trayecto y calibre normales. Corazón de tamaño normal. No se observan adenopatías hiliares o mediastínicas. En el arco posterior de la cuarta costilla izquierda, se observa una lesión lítica de al menos 68 mm que provoca abombamiento y destrucción cortical de ese nivel. Ateromatosis marginal de la aorta y vasos supra aórticos. Nódulo tiroideo izquierdo de 26 mm. Espondilosis multisegmentaria en cuerpos vertebrales dorsales.
Impresión: Lesión lítica costal izquierda compatible con una metástasis. Nódulo pulmonar derecho de aspecto neoplásico, que si bien puede corresponder a una lesión metastásica, por sus características no es posible descartar una neoplasia primaria. Nódulos pleurales derechos que sugieren un compromiso pleural secundario. Nódulo pulmonar izquierdo inespecífico. Ateromatosis aórtica y de vasos supra aórticos. Nódulo tiroideo izquierdo.